Informe de TC de tórax
Descripción de hallazgos: Gran masa mediastpinica heterogénea ocupando la región paratraqueal y ventana aortopulmonar, que mide 8.4 x 5.7 cm, que comprime o desplaza las estructuras vecinas. La vena cava superior contacta ampliamente la masa, sin embargo está permeable. Se asocia a adenopatías prevasculares, mediastínicas superiores, paraaórticas y subcarinal. Además hay adenopatías en región supraclavicular de 27 mm y otra de 12 mm. Compresión extrínseca de porción distal de la traquea. Bronquios lobares y segmentarios permeables Se observan nódulos, de 4 mm en segmento posterior LSD, 1 mm subpleural en segmento lateral de lóbulo medio, 2 nódulos de 2 mm en segmento superior de LID, uno de 5 mm en segmento anterior de LSI, 2 mm en lingula, 3 mm en segmento superior de LII, y 4 mm en segmento basal posteromedial de LII. Además se observan áreas de enfisema centrolobulillar aislado en ambos lóbulos superiores. No se observa derrame pleural. Grandes vasos mediastínicos de trayecto y calibre normal. Tronco de arteria pulmonar mide 22 mm. Corazón de tamaño normal. Derrame pericárdico leve
Impresión diagnóstica: Masa mediastínica asociada a adenopatías mediastinicas y cervicales con características sospechosas de una enfermedad linfoproliferativa. Pequeños nódulos pulmonares de naturaleza indeterminada. Enfisema centrolobulillar. Leve derrame pericárdico.